Hallazgos:
Examen técnicamente adecuado, con buena opacificación de la arteria pulmonar y sus ramas. No se observan defectos de llene en el árbol arterial pulmonar compatibles con trombos. Grandes vasos mediastínicos sin alteraciones. El tronco de la arteria pulmonar de 28 mm de diámetro. Placas de ateroma calcificadas en la periferia del cayado aórtico. Corazón aumentado de tamaño, con relación VD/VI mayor a 1. Leve derrame pericárdico. Adenopatías paratraqueales inferiores derechas, retrotraqueales, subcarinales, para aortica, prevertebrales bilaterales y paraesofágicas, siendo estas últimas las de mayor tamaño (14 mm en el eje menor). Pequeños linfonodos hiliares bilaterales, de hasta 8 mm en su eje menor. No se observa derrame pleural. Árbol traqueo-bronquial principal permeable. Pulmones adecuadamente insuflados, sin imágenes de condensación. Tenues opacidades mal definidas en vidrio esmerilado bilaterales, inespecíficas. Opacidad nodular mixta, con un halo hipodenso, de 5 mm, en la periferia del segmento superior del lóbulo inferior derecho. Atelectasias subsegmentarias bi basales. Higado de forma y tamaño normales, con signos de edema periportal. Adenopatías en el hilio hepático (14 mm en el eje menor), en el ligamento gastro hepático (19 mm en su eje menor) y retroperitoneales (hasta 19 mm en su eje menor). Lesión quística renal izquierda de 14 mm. Esqueleto torácico sin lesiones traumáticas ni infiltrativas evidentes.

Impresión:
Examen sin evidencias de tromboembolismo pulmonar. Adenopatías mediastínicas, del hilio hepático, del ligamento gastro hepático y retroperitoneales. Opacidad nodular mixta en el lóbulo inferior derecho y opacidades en vidrio esmerilado bilaterales, inespecíficas. Considerar orígen inflamatorio-infeccioso. Leve cardiomegalia. Leve derrame pericárdico. Ateromatosis cálcica de la aorta torácica.